Informe de TC de tórax

Descripción de hallazgos:
Árbol tráqueo-bronquial principal permeable. Grandes vasos mediastínicos de trayecto y calibre normal. Pulmones bien insuflados, persisten múltiples nódulos centrolobulillares, con morfología en árbol en brote en los segmentos anterior del LSD y en el segmento posterobasal del LID, y a nivel de la língula y segmentos postero y anterobasal del LII, asociado a leve engrosamiento peribronquial y discreto vidrio esmerilado a este nivel. No se observa derrame pleural. No se observa linfonodos mediastínicos aumentados de tamaño. Resto del examen sin cambios que consignar.

Impresión:
Nódulos centrolubulillares, con morfología de árbol en brote en los lugares antes descritos, que impresiona corresponder a una bronquiolitis de probable etiología infecciosa. Considerar entre los diagnósticos diferenciales infección por micobacterio atipico.